Descripción de hallazgos:
Resolución parcial del derrame pleural derecho, persistiendo leve derrame tabicado en receso superior y posterolateral, con engrosamiento y realce pleural difuso. Tubo de pleurostomía derecho con extremo en aspecto medial de la cisura mayor. Leve neumotórax derecho. Reexpansión del LM y lóbulo superior derecho. Persiste atelectasia del lóbulo inferior derecho. Disminución de calibre del bronquios segmentarios basales del lóbulo inferior derecho y de tributarias de la vena pulmonar inferior derecha. Área hipodensa en la periferia del segmento basal posterior del lóbulo inferior derecho, con nivel hidroaéreo. Persisten múltiples nódulos excavados bilaterales y otros con contenido hipodenso, que compromete las distintos segmentos pulmonares, que no han variado significativamente y se hacen evidentes lesiones en los segmentos del pulmón reexpandido. Miden hasta 25 mm el mayor. Se ha agregado derrame pleural a izquierda leve. Corazón sin cambios. No hay evidencia de derrame pericárdico. Ateromatosis aortocoronaria. Placa estenótica calcificada moderada en origen de arteria subclavia izquierda. Arteria pulmonar de calibre conservado. Se observa linfonodos mayores de 10 mm. Pequeñas adenopatías torácicas internas bilaterales de 4 mm. Tiroides multinodular, con nódulo de 14 mm a derecha, sin cambios. Cambios degenerativos y esclerosis de algunas plataformas vertebrales. Lesiones óseas mixtas de cuerpos vertebrales y esternón. Leve enfisema las partes blandas torácicas derecha.

Impresión:
Importante diminución del derrame pleural derecho. Leve neumotórax derecho residual. Leve derrame pleural izquierdo. Reexpansión parcial del pulmón derecho. Múltiples nódulos excavados pulmonares bilaterales, con lesión de mayor tamaño en lóbulo inferior derecho, sin cambios. Resto sin cambios.